INFORME DE TC DE TÓRAX
HALLAZGOS: Vía aérea principal permeable. Pulmones bien insuflados. No se observan focos de condensación ni nódulos de aspecto sospechoso. Pequeños nódulos pulmonares bilaterales menores de 3 mm, algunos calcificados, sin cambios. Atelectasia subsegmentaria basal izquierda de similares características a estudio previo. No se observa derrame pleural ni pericárdico. Vasos mediastínicos de calibre y trayecto conservados, con pequeñas placas de ateroma en troncos supraaórticos. No se observa adenopatías mediastínicas. Cambios degenerativos de la columna dorsal, sin cambios respecto a estudio previo. No se observa lesiones óseas destructivas.
IMPRESIÓN: Examen sin cambios respecto a examen previo.